Tomografía computada de tórax
Hallazgos: Vía aérea central permeable. Enfisema pulmonar leve de distribución preferente paraseptal que predomina lóbulos superiores. Cuatro nódulos en vidrio esmerilado puro en el lóbulo superior derecho, de entre 9 y 12 mm, parcialmente delimitados (imagen 97, 128). Dicho segmento pulmonar no estaba incluido en el rango del examen previo. Nódulo sólido con contacto pleural periférico en lóbulo inferior derecho de 7 mm (imagen 162). Escasas opacidades peribronquiales en ambos lóbulos inferiores, posiblemente reflejando fenómenos inflamatorios tipo bronquiolitis. Barra de fibrosis paravertebral en lóbulo inferior derecho adyacente a grueso osteofito vertebral. En el mediastino no se observan adenopatías, el corazón es de tamaño normal. La aorta ascendente mide 41 mm. Hay calcificación leve del arco y segmento descendente de la aorta torácica. Ganglio calcificado en hilio pulmonar izquierdo.
Impresión: Enfisema leve. Nódulo sólido del lóbulo inferior derecho de naturaleza indeterminada, el que permanece estable. Nódulos subsólidos múltiples del lóbulo superior derecho, pudieran ser de origen inflamatorio, se sugiere controlar con tomografía computada en tres a seis meses. Tenues focos de bronquiolitis bibasales. Dilatación leve de aorta ascendente.